TC de tórax
Descripción de hallazgos: Árbol tráqueo-bronquial principal permeable. Pulmones sin imágenes de condensación ni nódulos mayores de 3 mm. Atelectasia subsegmentaria lingular. Algunos signos de hipoinsuflación. No se observa derrame pleural. No se observa linfonodos mediastínicos aumentados de tamaño. Corazón de tamaño normal. Grandes vasos mediastínicos de trayecto y calibre normal. Calcificaciones parietales en la aorta. Mínimo resalte de la cortical de la quinta arco costal lateral izquierdo. Hipodensidad focal hepática de 10 mm en el lóbulo izquierdo.
Impresión: Mínimo resalte cortical de la quinta costilla izquierda sugerente de fractura no desplazada. Ateromatosis aórtica.